TC de tórax
Hallazgos: Árbol tráqueo-bronquial principal permeable. Grandes vasos mediastínicos de trayecto y calibre normal. Dos nodulos de 5 mm de diámetro en el segmento basal anteromedial del lobulo inferior izquierdo. No se observa derrame pleural. No se observa linfonodos mediastínicos aumentados de tamaño. Corazón de tamaño normal.
Impresión diagnóstica: Pequeños nodulos pulmonares de naturaleza indeterminada en el lobulo inferior izquierda.